Tomografía computada de tórax
Hallazgos: Árbol traqueo-bronquial principal permeable. Campos pulmonares sin imágenes de condensación. Pequeño nódulo de 3 mm en segmento superior del LID Superficies pleurales y pericardio sin alteraciones. No se observa derrame pleural. Corazón de tamaño normal. Grandes vasos mediastínicos de trayecto y calibre normales. Placas de ateroma calcificadas de aorta torácica y coronarias. No se observan linfonodos mediastínicos aumentados de tamaño. Adenopatía epipericárdica derecha, de 10 mm. En el séptimo arco costal anterior derecho hay una fractura en consolidación. Varices esofágicas en tercio distal.
Impresión: Pequeño nódulo pulmonar derecho de naturaleza indeterminada. Ateromatosis cálcica de aorta torácica y coronarias. Varices esofágicas. Adenopatía epipericárdica derecha. Fractura costal derecha.